TC DE TÓRAX
HALLAZGOS: Vía aérea principal permeable. No se observa imágenes de condensación. Imagen quística de 11 mm en língula. No se observa derrame pleural ni neumotórax. Grandes vasos mediastínicos de calibre normal. Corazón de tamaño normal. Leve cantidad de líquido pericárdico. Linfonodos mediastínicos de tamaño normal. Catéter subclavio derecho con extremo insinuado en vena cava superior.
IMPRESIÓN DIAGNÓSTICA: Mínimo derrame pericárdico.